TOMOGRAFÍA COMPUTADA DE TÓRAX

HALLAZGOS:
Numerosos focos de ocupación del espacio alveolar en ambos pulmones, el más extenso compromete parte del segmento ápico posterior del lóbulo superior izquierdo, extendiéndose hacia el segmento superior del lóbulo inferior y segmentos basales. La mayoría de ellos presentan contornos bien definidos y escaso broncograma aéreo. También se observa algunos nódulos pulmonares. Importante disminución de calibre del bronquio lobar inferior izquierdo en relación a la lesión pulmonar antes descrita. Se asocia a esto un patrón septal nodular que compromete difusamente ambos pulmones. En el mediastino se observan linfonodos paratraqueales bilaterales de aproximadamente 19 mm de diámetro en el eje menor. En la región subcarinal se observa linfonodos de aproximadamente 11 mm de diámetro en el eje menor. Numerosas lesiones blásticas en cuerpos vertebrales, costillas, escápulas, clavículas y esternón. Imagen nodular de 19 mm de diámetro en el cuerpo de la glándula suprarrenal derecha.

IMPRESIÓN:
Las imágenes descritas son compatibles con enfermedad pulmonar neoplásica multifocal, con linfangitis Ca , metástasis óseas y probable metástasis en glándula suprarrenal derecha.